HALLAZGOS:
Árbol traqueo-bronquial principal permeable. Densidades nodulares centrolobulillares asociadas a pequeños focos de relleno alveolar periféricos en los segmentos basales del lóbulo inferior izquierdo, con algunas impactaciones mucosas de la vía aérea distal. Nódulos calcificados de 7 mm en el segmento anterior del lóbulo superior derecho y otro de 3 mm en el segmento apical del mismo lóbulo, benignos. No se observa derrame pleural. Corazón de tamaño normal. Extensas calcificaciones coronarias. No se observa derrame pericárdico. Grandes vasos mediastínicos de trayecto y calibre normales. Ateromatosis del arco aórtico, de la aorta descendente y aorta abdominal. No se observa linfonodos mediastínicos aumentados de tamaño. Hernia hiatal gigante, con estómago intratorácico este presenta malrotación en sentido órgano - axial. Fractura por aplastamiento de T12. Espondilosis y osteocondrosis multisegmentaria. Cálculo calcificado en el lumen vesicular. Nódulos hipodensos exofíticos renales derechos de aspecto quístico.

IMPRESIÓN:
Hernia hiatal gigante, con estómago intratorácico, según lo descrito. Nódulos centrolobulillares y pequeños focos de relleno alveolar en el lóbulo inferior izquierdo, considerar aspiración. Fractura por aplastamiento de T12. Ateromatosis aórtica y coronaria. Colelitiasis.